Informe de TC de tórax
Hallazgos: Tubo traqueal a 35 mm de la carina. Pulmones sin imágenes de condensación. Atelectasias pasivas subsegmentarias bilaterales. Nódulo sólido de 4 mm en el segmento posterior del LSD (imagen 81). Derrame pleural leve bilateral. Corazón de tamaño aumentado. Engrosamiento de la pared del VD. Pericardio sin alteraciones. Ateromatosis aortica, de vasos supraaórticos y coronaria. El tronco de la arteria pulmonar mide 36 mm. Trombosis de vena yugular interna izquierda en su porción distal, en disminución de calibre de la vena yugular derecha distal y trombo lineal en la vena cava superior con una pequeña calcificación. Adenopatía subcarinal de 12 mm. Esclerosis ósea difusa. Destaca fenómenos erosivos de plataformas vertebrales T12-L1 y cambios inflamatorios del disco y tejido adiposo adyacente. Tiroides aumentada de tamaño en forma difusa. Catéter venoso femoral derecho con extremo distal en aurícula derecha.
Impresión diagnóstica: Derrame pleural leve bilateral. Nódulo pulmonar derecho, inespecífico. Cardiomegalia. Signos de Hipertensión pulmonar. Ateromatosis calcificada aortica, vasos supraaorticos y coronarias. Signos de espondilodiscitis T12-L1, se sugiere complementar con estudio dirigido. Bocio difuso.